Informe de TC de tórax

Hallazgos:
Tráquea y bronquios principales permeables. Leve engrosamiento parietal bronquial difuso. Bronquiolectasias en el segmento inferior lingular y segmento medial del lóbulo medio. Impactaciones mucosas de la vía aérea distal. No se observa nódulos pulmonares. Pequeños engrosamientos pleuroparenquimatosos apicales posterolaterales bilaterales, inespecíficos. No se observan focos de condensación. No se identifica derrame pleural ni pericárdico. Corazón de tamaño normal. Grandes vasos mediastínicos de calibre conservado. Ateromatosis aórtica, con placas calcificadas. No se observan linfonodos mediastínicos, hiliares ni axilares aumentadas de tamaño. Cambios postquirúrgicos de mastectomía izquierda. Marcadores metálicos en región axilar izquierda. Hemangioma del cuerpo vertebral de D11. No se observan lesiones óseas traumáticas ni destructivas. Incurvación escoliótica en columna dorsal superior de convexidad izquierda.

Impresión diagnóstica:
Algunas bronquiectasias en lóbulo medio y língula y leves signos inflamatorios de la vía aérea.